Informe de TC de tórax
Descripción de hallazgos: Árbol tráqueo-bronquial principal permeable. Pulmones bien insuflados, sin focos de condensación pulmonar. Se identifica al menos 6 pequeños nódulos pulmonares menores de 4 mm de diámetro en ambos pulmones. Grandes vasos mediastínicos de trayecto y calibre normal. No se observa linfonodos mayores de 10mm de diámetro. No se observa derrame pleural. Corazón de tamaño normal.
Impresión diagnóstica: Pequeños nódulos pulmonares de aspecto tomográfico indeterminado. Por su pequeño tamaño, se sugiere controlar en un plazo no menor a un año.